DESCRIPCIÓN DE HALLAZGOS: Adecuada opacificación del tronco de la arteria pulmonar. Este es de calibre normal y permeable, al igual que las ramas principales y segmentarias, con excepción de la arteria segmentaria basal lateral del lóbulo inferior izquierdo, que presenta un defecto de llenado y disminución de su calibre. Aumento de tamaño de cámaras cardíacas. Relación VD/VI menor a 1. No se visualizan trombos intracavitarios. Aorta y vena cava de trayecto y calibre normal. Ateromatosis cálcica de la aorta. Se observan stents en arterias coronarias descendente anterior, circunfleja y derecha. Linfonodos mediastínicos calcificados prevasculares, pretraqueal y subcarinales de tamaño normal. Árbol tráqueo-bronquial principal permeable. Bronquiectadias varicosas del segmento lateral del lóbulo medio derecho. Finas bandas atelectásicas en el segmento basal lateral izquierdo. Se observa un nódulo cavitado de 19 mm de diámetro mayor con dos pequeños focos de cavitación en el segmento basal lateral del lóbulo inferior izquierdo. Se visualiza otro foco de condensación periférico de base pleural en el mismo segmento. Nódulos pulmonares calcificados bilaterales. Nódulo pulmonar en vidrio esmerilado de 7 mm en el segmento apicoposterior del lóbulo superior izquierdo. No se observa derrame pleural ni neumotórax.
IMPRESIÓN DIAGNÓSTICA: Defecto de llenado y disminución de calibre de la arteria segmentaria basal lateral izquierdo, compatible con TEP crónico, no se demostró trombos de aspecto agudo. Foco de condensación subpleural y banda atelectásica del segemto basal lateral izquierdo, probablemente secuelas de infarto pulmonar. Nódulo pulmonar cavitado del segmento basal lateral izquierdo. Nódulo pulmonar en vidrio esmerilado del lóbulo superior izquierdo, de naturaleza indeterminada. Se sugiere controlar. Nódulos pulmonares calcificados bilaterales y linfonodos mediastínicos calcificados de aspecto residual. Bronquiectasias varicosas del lóbulo medio derecho. Cardiomegalia global. Stents de arterias coronarias.